Hallazgos:
Árbol tráqueo-bronquial principal permeable. Grandes vasos mediastínicos de trayecto y calibre normal. Aorta con calcificaciones parietales. Calcificación de arterias coronarias. En región apical del lóbulo superior izquierdo se observa un área de mayor atenuación de contornos irregulares, en la que participa parénquima pulmonar con bronquiectasias por tracción y tejido adiposo extrapleural traccionado. No presenta variaciones significativas con radiografía previa del año 2010 rescatada de archivo de imágenes. . Áreas focales de patrón reticular de predominio basal y periférico, asociadas a discreto engrosamiento pleural. . Pulmones bien insuflados, No se observa derrame pleural. No se observa linfonodos mediastínicos aumentados de tamaño. Corazón de tamaño normal.

Impresión:
Opacidad focal del verticel del lóbulo superior izquierdo, con aspecto de lesión cicatricial. Ateromatosis aórtica y coronaria. Escasas imágenes de fibrosis pulmonar cortical sin atributos de especificidad.